Tomografía computada de tórax
Descripción de hallazgos: Ha disminuido significativamente en derrame pleural derecho, que es leve en este estudio y consecuentemente hay mejor expansión del parénquima. Persiste una extensa imagen de ocupación del espacio aéreo de contorno redondeado en el lóbulo inferior derecho, con aspecto de una masa, que mide 8,8 x 6,6 cm, con centro necrótico, excavada Se asocia a adenopatías mediastínicas subcarinales, paratraqueales e hiliares derechas, de estructura heterogénea con dos de contraste y centro de menor densidad que puede corresponder a necrosis. La mayor de ellas mide 3,9 cm en el eje mayor. En el resto del parénquima pulmonar se observan signos de enfermedad pulmonar intersticial con densidades lineales e interfases irregulares de predominio cortical asociadas a bronquiectasias por tracción. Pequeño foco de relleno alveolar paracisural izquierdo que no estaba presente previamente. Enfisema sin variaciones. Corazón y grandes vasos sin variaciones. En el abdomen se observa una gran masa suprarrenal izquierda de 6,6 x 6,1 cm, heterogénea con el uso de contraste. No se observan evidentes lesiones óseas. Enfisema de las partes blandas de la pared torácica derecha.
Impresión: Disminución significativa del derrame pleural derecho. Lesión excavada en el lóbulo inferior derecho sospechosa de una neoplasia pulmonar. Adenopatías mediastínicas. Masa suprarrenal izquierda. Enfermedad pulmonar intersticial y enfisema.